HALLAZGOS:
Tráquea y bronquios principales permeables. Patrón reticular bilateral, tanto peribroncovascular como periférico, asociado a bronquiectasias y bronquiolectasias por tracción y la atenuación en mosaico, con áreas de vidrio esmerilado y otro lobulillos de baja densidad con disminución del calibre de los vasos. El compromiso es asimétrico, mayor a derecha, con cierto predominio basal, pero también hay compromiso de las regiones anterolaterales de los lóbulos superiores. No se identifica panalización. Nódulos calcificados bilaterales, de aspecto benigno. No se observan nódulos sospechosos. No se observan focos de condensación. No se observa derrame pleural ni pericárdico. Corazón de tamaño normal. Grandes vasos de calibre normal. Ateromatosis aórtica y coronaria. No se observaron adenopatías. Nódulos mamarios completamente calcificados bilaterales de hasta 5 mm. Hemangioma del cuerpo vertebral de D12. Contorno nodular cortical del riñón izquierdo, que se sugiere evaluar en forma dirigida.

IMPRESIÓN:
Enfermedad pulmonar intersticial fibrosante con patrón no UIP. Entre los diagnósticos diferenciales considerar neumonitis por hipersensibilidad crónica y enfermedad colágeno vascular. Ateromatosis aórtica y coronaria.